Antecedentes: Ca de esófago operado.
Hallazgos: Árbol traqueo-bronquial principal permeable. Atelectasia parcial del lóbulo inferior derecho. Ascenso de estómago y tejido de densidad grasa en hemitórax derecho. Anastomosis gastro-esofágica permeable. No se observan focos de condensación ni nódulos sospechosos. No se observa derrame pleural. Corazón de tamaño normal. Grandes vasos mediastínicos de trayecto y calibre normales. Clips de sutura en mediastino. No se observan linfonodos mediastínicos aumentados de tamaño. Esqueleto torácico sin lesiones traumáticas ni infiltrativas evidentes. Pequeño foco de enostosis en la segunda costilla izquierda.
Impresión: Ascenso de estómago con anastomosis gastro-esofágica permeable. Atelectasia secundaria parcial del lóbulo inferior derecho.